INFORME DE TC DE TÓRAX
HALLAZGOS: Árbol traqueo bronquial principal permeable. No se observan imágenes de condensación. Nódulo de 5 mm en segmento latero-anterior del lóbulo inferior derecho (imagen 100). Nódulo sólido de 4 mm en segmento lateral del lóbulo inferior izquierdo (im 104). Superficies pleurales y pericardio sin alteraciones. Corazón de tamaño normal. Aorta de 35 mm de diámetro en su porción ascendente, con calcificación parietal a nivel del arco aórtico. Tronco de la arteria pulmonar de calibre normal. Trayecto de los vasos mediastínicos sin alteraciones. No se observan linfonodos mediastínicos aumentados de tamaño. Esqueleto torácico sin lesiones traumáticas ni destructivas evidentes.
IMPRESIÓN: Nódulos pulmonares de naturaleza indeterminado, por lo que se sugiere controlar. Ateromatosis de la aorta.